Informe de TC de tórax

Hallazgos:
Vía aérea principal permeable. Moderado enfisema pulmonar centrolobulillar. Bandas atelectásicas basales izquierdas. No se observa focos de condensación ni nódulos pulmonares de morfología sospechosa. No se identifica derrame pleural, tampoco adenopatías. Grandes vasos mediastínicos permeables y de calibre normal. Corazón de tamaño normal. Leve cantidad líquido pericárdico. Sin lesiones óseas de carácter agresivo.

Impresión diagnóstica:
Mínimo derrame pericárdico.